Hallazgos: Compromiso pulmonar difuso, caracterizado por interfases irregulares, bronquioloectasias por tracción. Finas imágenes reticulares, sin evidencia de panalización, y redistribución preferente periférica, sin un gradiente apical - basal significativo, hay marcado mayor compromiso del segmento anterior del lóbulo superior izquierdo y la lígula. Traquea y bronquios permeables. Existe moderada distorsión de bronquios en el nivel segmentario. Ganglios calcificados en la región paratraqueal inferior. Adenopatias de hasta 10 mm subcarinales. Corazón y vasos del mediastino de calibre y trayecto normal. No hay derrame pleural ni pericardico.
Impresión: Enfermedad pulmonar difusa, con abundante elementos de fibrosis, sin componente significativo en vidrio esmerilado ni consolidación. El patrón corresponde a posible UIP, desde el punto de vista morfológico. El tronco de la arteria pulmonar mide 28 mm.